TC de tórax
Descripción de hallazgos: Valvula aórtica de morfología tricúspide, de velos finos y sin calcificaciones. Dilatación de la raíz aórtica, que alcanza un calibre máximo de 55 mm a nivel de la región sinusal. No se distingue la unión seno tubular, la cual se encuentra dilatada en continuidad con la aorta ascendente proximal. Dilatación aneurismática de la aorta ascendente en su segmento proximal, con calibre máximo de 61 mm, disminuyendo su calibre progresivamente hacia distal. Restantes segmentos de la aorta torácica de calibre normal, sin alteraciones parietales significativas. En particular no identifico flaps de disección ni imágenes sugerentes de hematomas intramurales. Medidas aproximadas de la raíz y aorta torácica son: Anillo: 22 x 28 mm. Región sinusal 50 x 50 x 55 mm. Aorta ascendente proximal máximo 61mm. Aorta ascendente distal 31mm. Arco aórtico 30 mm. Aorta descendente 25 mm. Aorta a nivel del diafragma 22 mm. Normal origen de los vasos coronarios, con algunas placas calcificadas. Troncos supraaórticos de configuración habitual y calibre normal, elongados, sin estenosis significativas. Tronco arterial pulmonar de 30 mm. Corazón de tamaño normal. Pericardio fino, sin derrame significativo. No se observa derrame pleural. Vía aérea central principal permeable. No se observan imágenes de condensación ni nódulos sospechosos. Bandas parenquimatosas en el aspecto posterior de ambos lóbulos inferiores, que pudieran ser de origen atelectásico. Bronquiectasias cilíndricas en segmento superior del lóbulo inferior derecho. No identifico adenopatías mediastínicas. Esqueleto torácico sin lesiones agresivas.
Impresión: Aneurisma de la raíz y de aorta ascendente. No identifico signos sugerentes de síndrome aórtico agudo en evolución. Ateromatosis de vasos coronarios.